Hallazgos:
Árbol tráqueo-bronquial principal permeable. Grandes vasos mediastínicos de trayecto y calibre normal. Calcificaciones aórticas parietales. Pulmones bien insuflados, sin imágenes de condensación. Nódulos en relación a cisura menor, de hasta 5 mm, sin cambios respecto a examen previo. No se observa derrame pleural. Persisten los linfonodos mediastínicos de mayor tamaño y número que lo habitual, aunque menores de 10 mm. Destacan los ubicados en la cadena mamaria izquierda y paraesofágicos que no son de observación habitual. Se ha hecho evidente una adenopatía axilar izquierda de 12 mm. A derecha los linfonodos son prominentes, pero no categóricamente patológicos. Corazón de tamaño normal.

Impresión:
Persistencia de linfonodos mediastínicos levemente aumentados de tamaño. Adenopatía axilar izquierda. Linfonodos cisurales sin cambios respecto a examen previo.